TC de tórax
Descripción de hallazgos: Árbol tráqueo-bronquial principal permeable. Se observa engrosamiento de las paredes bronquiales de predominio central y bilateral que determina leve estenosis irregular del lumen. Bronquiectasias cilíndricas en el segmento anterior LSD, língula y segmento superior y basal posterior del LII asociada a opacidades nodulares y áreas en árbol en brote sugerentes de impactacion mucosa. Grandes vasos mediastínicos de trayecto y calibre normal. Corazón de tamaño normal. Pulmones bien insuflados. Leve enfisema centrolobulillar. Nódulo sólido en segmento anterior del LSD de 5 mm. Nódulo sólido en segmento posterior del LSD que mide 5 mm. Nódulo sólido adosado en segmento apical del LSD de 4mm. Nodulo solido de 4 mm en segmento superior del LID. Nodulo solido adosado a la cisura de 6 mm en el segmento lateral del lóbulo medio. Opacidad irregular apical izquierda de aspecto cicatricial. Foco de relleno alveolar en la língula inferior. No se observa derrame pleural. No se observa linfonodos mediastínicos aumentados de tamaño. Cambios degenerativos de columna dorsal.
Impresión diagnóstica: Los hallazgos descritos son sugerentes de enfermedad de la vía aérea caracterizada por bronquiectasias e impactacion mucosa. Leve enfisema centrolobulillar. Nódulos pulmonares de naturaleza indeterminada.